TC de tórax

Hallazgos:
Se obtiene contraste adecuado de la arteria pulmonar y sus ramas. No se observa defectos de llene sugerentes de trombos. El tronco de la arteria pulmonar se observa de calibre normal. Cámaras cardíacas de tamaño normal. Relación ventrículo derecho - ventrículo izquierdo menor a 1. No se observa focos de condensación pulmonar. Finas bandas atelectásicas en las bases. Árbol traqueo bronquial principal permeable. Variante anatómica en el arco aórtico, con arteria subclavia derecha aberrante. Ateromatosis cálcica aórtica. No se observan linfonodos mediastínicos aumentados de tamaño. Calculos en vesicula biliar.

Impresión:
Examen negativo para tromboembolismo pulmonar. Arteria subclavia derecha aberrante. Colelitiasis.